Tomografía computada de tórax

Descripción de hallazgos:
Al comparar con estudio previo han disminuido significativamente los focos de condensación de ambos lóbulos superiores. Actualmente sólo se observa un foco de condensación en el segmento ápico posterior del lóbulo superior derecho. En el lóbulo superior izquierdo se aprecia aumento de densidad en vidrio esmerilado. Condensación atelectásica sub pleural basal bilateral. Ha disminuido el derrame pleural. Grandes vasos y corazón sin variaciones. No se observan linfonodos mediastínicos mayores de 10 mm.

Impresión:
Disminución significativa del compromiso pulmonar visible en estudio anterior.